Informe de TC de tórax

Hallazgos:
Adecuada opacificación del tronco arterial pulmonar y sus ramas principales, no identificando defectos de llene sugerentes de tromboembolismo pulmonar. Corazón de tamaño normal. Relación VD / VI menor de 1. Algunas calcificaciones en vasos coronarios. Tronco de la arteria pulmonar de 26 mm. Aorta torácica de calibre conservado, con mínima ateromatosis calcificada en el arco y en región sinusal. Vía aérea central principal permeable. Focos de condensación bilaterales de predominio periférico y hacia el aspecto posterior de ambos campos pulmonares, mayor hacia las bases. Algunas tenues opacidades en vidrio esmerilado asociadas. No identifico nódulos sospechosos mayores de 5 mm. No se aprecia derrame pleural ni pericárdico. Linfonodos mediastínicos menores de 10 mm. Esqueleto torácico sin lesiones agresivas evidentes.

Impresión:
Estudio sin evidencia de tromboembolismo pulmonar. Hallazgos altamente sugerentes de Neumonía Covid 19. Ateromatosis aórtica y de vasos coronarios.